Informe de TC de tórax
Descripción de hallazgos: Vía aérea principal permeable. Moderada cantidad de secreciones en bronquio fuente izquierdo y en el bronquio para el LII. Tubo traqueal con extremo distal a 3 mm de la carina, en posición baja. Pulmones menos insuflados. Persisten las extensas opacidades pulmonares bilaterales observando aumento de las áreas de condensación, siendo mayores por ejemplo, en el segmento superior del LII, en língula superior y hacia el aspecto posterior y basal de ambos lóbulos inferiores. Se han agregado bandas pleuroparenquimatosas y distorsión de la arquitectura bronquial en prácticamente todos los lóbulos pulmonares, siendo más evidentes en los segmentos anteriores de ambos lóbulos superiores, en lóbulo medio y língula superior. Ha aparecido derrame pleural bilateral leve. El tronco de la arteria pulmonar mide de 30 mm de diámetro. Ateromatosis leve calcificada aórtica y de vasos supraaórticos. Catéter venoso yugular derecho con extremo distal en vena cava superior y otro de inserción periférica a derecha, con extremo distal vena subclavia. Corazón de tamaño normal, con mínimo líquido pericárdico. Linfonodos mediastínicos menores de 10 mm. Sonda enteral con extremo distal en el fondo gástrico.
Impresión: Control de neumonía covid 19 conocida, observando aumento de las áreas de condensación y de las bandas pleuroparenquimatosas asociadas a distorsión de la arquitectura bronquial. Se ha agregado leve derrame pleural bilateral y mínimo pericárdico. Tubo traqueal en posición baja. El resto sin cambios significativos.